Informe de TC de tórax

Hallazgos:
Tráquea y bronquios principales permeables. No se identifican imágenes de condensación ni nódulos pulmonares de aspecto sospechoso. Leve engrosamiento intersticial periférico bilateral de predominio en bases, de aspecto congestivo. Bandas atelectásicas subsegmentarias en lóbulo medio y del campo pulmonar izquierdo, mayor en língula. Corazón aumentado de tamaño, con marcada dilatación de cavidades izquierdas. Severa calcificación valvular aórtica. Severo derrame pericárdico ocupando todos los recesos, con densidad líquida. No se observan calcificaciones parietales ni engrosamiento categórico del pericardio. No se identifica neumomediastino. Derrame pleural bilateral laminar. Tronco de la arteria pulmonar de calibre normal. Aorta torácica de calibre normal en todos sus segmentos, en porción tubular ascendente alcanza los 38 mm. Tronco vasculares supraaórticos permeables, con pequeña placa calcificada en origen subclavia izquierda. Origen de AC común izquierda desde tronco braquiocefálico. Pequeñas adenopatías hipodensas mediastínicas de hasta 11 mm en grupos paratraqueales y de 10 mm en hilios pulmonares. No se identifican lesiones óseas destructivas ni infiltrativas evidentes. En segmentos visibles del abdomen se identifican cálculos en grupos caliciales y en pelvis del riñón izquierdo.

Impresión diagnóstica:
Severo derrame pericárdico. Cardiomegalia a expensa cavidades izquierdas. Esclerosis valvular aórtica severa. Signos de congestión pulmonar. Pequeñas adenopatías mediastínicas, probablemente reactivas. Cálculos en grupos caliciales y en pelvis del riñón izquierdo.